Informe de TC de tórax
Hallazgos: Se logra adecuado contraste a nivel de arteria pulmonar y ramas segmentarias. No se observa defectos de llene sugerentes de trombos. Arteria pulmonar a nivel de la bifurcación de calibre normal, mide 25 mm de diámetro. Cámaras cardiacas de tamaño normal, sin desviación de septo y con relación VD/VI menor a 1. Grandes vasos mediastínicos de trayecto y calibre normales. No se identifica dilatación de las arterias bronquiales, las que se originan desde aorta descendente, la derecha como un tronco intercostobronquial y la izquierda en forma independiente. Derrame pleural derecho de leve cuantía. No se observa linfonodos mediastínicos aumentados de tamaño. Árbol tráqueo-bronquial principal permeable. Pulmones bien insuflados, sin imágenes de condensación ni nódulos mayores de 4 mm. Tenues opacidades en vidrio esmerilado peribroncovasculares en ambos lóbulos superiores de predominio central, mas tenues que en estudio previo. Enfisema centrolobulillar leve. Tiroides aumentada de tamaño, el lóbulo tiroideo izquierdo mide 30 mm en el eje anteroposterior. Parénquima renal bilateral disminuido de grosor. Tubo en la cavidad peritoneal, a nivel del cuadrante superior derecho del abdomen. Cuerpo extraño con densidad metálica en el plano muscular en la pared anterior del hemotórax izquierdo.
Impresión: Examen sin evidencia de tromboembolismo pulmonar. Opacidades en vidrio esmerilado en ambos lóbulos superiores, que en el contexto clínico del paciente pueden corresponder a focos de hemorragia pulmonar, mas tenues que en estudio previo. Leve enfisema pulmonar. Derrame pleural derecho de leve cuantía. Bocio.